Tomografía computada de tórax
Hallazgos: Examen técnicamente adecuado, con buena opacificación de la arteria pulmonar y sus ramas. No se observan defectos de llene en el árbol arterial pulmonar sugerente de trombos. Tronco de la arteria pulmonar de 22 mm de diámetro. Cámaras cardiacas de tamaño conservado, con relación VD/VI < 1. Grandes vasos mediastínicos sin alteraciones. Ateromatosis cálcica de aorta y vasos supraaórticos. Adenopatía subcarinal de 13 mm. No se identifican otros linfonodos mediastínicos aumentados de tamaño. Superficies pleurales y pericardio sin alteraciones. Árbol traqueo-bronquial principal permeable. En los segmentos apical y posterior del lóbulo superior derecho y superior del lobulo inferior ipsilateral se observan cicatrices parenquimatosas irradiadas desde el hilio, asociado a atelectasias subsegmentarias y multiples calcificaciones, de aspecto secuelar. No se observan imágenes de condensación ni nódulos sospechosos.. Esqueleto torácico sin lesiones.
Impresión: Examen sin evidencias de tromboembolismo pulmonar. Cambios parenquimatosos descritos, de aspecto secuelar, correlacionar con antecedentes. Ateromatosis cálcica aortica y vasos supraaórticos de escasa cuantia. Adenopatía subcarinal, inespecífica.